Descripción de hallazgos: Tráquea y bronquios principales permeables. Atelectasias planas en los segmentos basales de ambos lóbulos inferiores. Pequeñas opacidades nodulares subpleurales y paracisurales, no observo nódulos pulmonares de aspecto sospechoso. Aorta y arteria pulmonar de calibre normal. Vía venosa para catéter de hemodiálisis derecha, con extremo distal a nivel de la aurícula derecha. Corazón de tamaño normal Derrame pericárdico de leve cuantía. Mínimo derrame pleural bilateral. Edema del tejido adiposo celular subcutáneo y mediastínico. Engrosamiento y aumento de la densidad de las partes blandas a nivel de la confluencia yúgulo subclavia derecha, que puede guardar relación con procedimiento de instalación de catéter venoso.